Descripción de hallazgos:
Estudio limitado por adquisición en espiración y artefacto de movimiento respiratorio. Vía aérea central permeable. Se observan múltiples nódulos pulmonares sólidos, vascularizados bilaterales, a modo de ejemplo un nódulo adosado al hilio pulmonar derecho de 18 mm, (imagen 129) un nódulo perivascular en lóbulo medio de 13 mm (imagen 150) y nódulo de 11 mm en lóbulo superior izquierdo (imagen 102). Atelectasias subsegmentarias en ambos lóbulos inferiores. Derrame pleural laminar izquierdo. Silueta cardíaca de tamaño normal. No observo adenopatías hiliares, ni mediastínicas. Sonda enteral por esófago torácico con extremo distal dirigido al abdomen. Vasos del mediastino de calibre y configuración normales. Vía venosa subclavia izquierda con extremo en tronco venoso izquierdo. Nódulo intramuscular vascularizado peri escapular derecho. En la cabeza humeral derecha se aprecia una lesión de predominio lítica, posiblemente secundaria. Nódulo vascularizado del lóbulo izquierdo de la glándula tiroides, de 28 mm.

Impresión:
Múltiples nódulos pulmonares sugerentes de implantes secundarios. Lesión de la cabeza humeral derecha y nódulo en la región dorsal derecha sugerentes de implantes. Las lesiones de aspecto secundario descritas presentan intensa vascularización. Nódulo tiroideo.